TOMOGRAFÍA COMPUTADA DE TÓRAX

DESCRIPCIÓN DE HALLAZGOS:
Árbol traqueo-bronquial principal permeable. Pulmones adecuadamente insuflados, sin imágenes de condensación ni nódulos sospechosos. Han disminuido en tamaño y densidad las densidades focales en vidrio esmerilado de los lóbulos superiores y han aparecido dos pequeños focos en el segmento superior del LII. Pequeño quiste pulmonar aéreo de 9 mm en el lóbulo inferior izquierdo. No se observa derrame pleural ni neumotórax. Corazón de tamaño normal. No se identifica derrame pericárdico. Grandes vasos mediastínicos de trayecto y calibre normales. No se observan linfonodos mediastínicos ni axilares aumentados de tamaño. Esqueleto torácico sin lesiones infiltrativas ni traumáticas. Nódulo tiroideo derecho hipodenso de 20 mm.

IMPRESIÓN DIAGNÓSTICA:
Remisión parcial de los focos de atenuación en vidrio esmerilado preexistentes y aparición de pequeños focos en LII. , sin características sugerentes de Aspergillosis pulmonar invasiva. Nódulo tiroideo derecho.